TC de tórax

Descripción de hallazgos:
Imagen lineal de densidad metálica con extremo proximal en vena braquiocefálica izquierda, la cual se continúa hacia caudal en el tórax y abdomen en el lumen de la vena cava superior e inferior, observándose hasta los segmentos visibles de la vena femoral superficial derecha. Árbol traqueo-bronquial principal permeable con tubo traqueal situado a 37 mm de la carina. Focos de condensación bilaterales, asociado a áreas vidrio esmerilado, de mayor tamaño que estudio previo. Imágenes de condensación - atelectasias bibasales también impresionan de mayor tamaño. Persiste el engrosamiento liso septal, de similar magnitud. Moderado derrame pleural bilateral, de mayor severidad. Corazón aumentado de tamaño. No se observa derrame pericárdico. Ateromatosis aortocoronaria y de vasos supraaórticos. Grandes vasos mediastínicos de trayecto y calibre normales. No se observan linfonodos mediastínicos aumentados de tamaño. Cambios degenerativos en columna dorsal. De forma incidental se observa en región pelviana un engrosamiento parietal de aspecto neoplásico del sigmoides medio, no estenosante, de aproximadamente 55 mm de longitud y 6 mm de espesor, asociado a adenopatías de la cadena mesentérica inferior de hasta 15 x 17 mm.

Impresión:
Focos de condensación bilaterales, de mayor tamaño respecto a estudio previo. Derrame pleural moderado, de mayor cuantía. Guía metálica con extremo proximal en vena braquiocefálica izquierda y distal en vena femoral superficial derecha. Engrosamiento parietal de aspecto neoplásico del colon sigmoides, asociado a adenopatías de la cadena mesentérica inferior, sugerentes de diseminación ganglionar.